TC de tórax

Hallazgos:
Árbol traqueo-bronquial principal permeable. Engrosamiento de paredes bronquiales bilateral. Sin imágenes de condensación ni nódulos sospechosos. Cambios cicatriciales en ápices pulmonares Superficies pleurales y pericardio sin alteraciones. Corazón de tamaño normal. Grandes vasos mediastínicos de trayecto y calibre normales. No se observan linfonodos mediastínicos aumentados de tamaño. Esqueleto torácico sin lesiones traumáticas ni infiltrativas evidentes

Impresión:
Signos inflamatorios bronquiales.